Tomografía computada de tórax
Hallazgos: Tubo de traqueostomía a 55 mm de la carina. Pulmones sin imágenes de condensación. La opacidad alveolar alargada en el segmento apicoposterior de LSI descrita previamente, se encuentra cavitada. Persisten las bronquiectasias, opacidades nodulares e imágenes de aspecto quístico en el lóbulo superior derecho, sin cambios. Tubo de drenaje izquierdo con extremo distal en la región posteromedial del espacio pleural del segmento superior del lóbulo inferior, sin cambios de posición. Hidroneumotórax a derecha, con componente intracisural, de leve mayor cuantía que estudio previo. Neumotórax laminar a izquierda, persiste el derrame pleural con signos de loculación, de discreta mayor cuantía. Leve neumomediastino con aumento de atenuación del tejido adiposo. La colección mediastínica anterior derecha y las colecciones periesofágicas son de similar tamaño que en estudio previo. El componente extrapleural de la colección posterior derecha es de leve mayor cuantía que en el estudio previo. Persiste colección en relación a la aorta descendente que se extiende hasta la crura diafragmática, de 10 mm de grosor, sin cambios significativos. Tubos de drenaje derechos, sin cambios de posición. Corazón de tamaño normal. No se observan linfonodos mediastínicos mayores a 10 mm. Catéter venoso central subclavio izquierdo con extremo distal en vena braquiocéfalica izquierda. Enfisema de partes blandas de la pared torácica a derecha y cervical sin cambios signififcativos. Esqueleto torácico sin lesiones traumáticas ni infiltrativas evidentes. Sonda enteral avanzada al estomago.
Impresión: Control de mediastinitis. Leve aumento de la colección extrapleural derecha posterior. Pequeño foco de relleno alveolar cavitado en el lóbulo superior izquierdo. Resto sin variaciones significativas.